Tomografía computada de tórax
Descripción de hallazgos: Árbol tráqueo bronquial principal permeable. Bronquiectasias cilíndricas en lóbulos inferiores y pequeña bronquiectasia quística en el segmento apicoposterior de lóbulo superior izquierdo. No se observa imágenes de condensación. Pequeño nódulo pulmonar de 3 mm en el segmento superior del lóbulo inferior derecho (imagen 112), posiblemente corresponda a impactación mucosa de la vía aérea periférica. Finas bandas atelectásicas bibasales. Superficies pleurales y pericardio sin alteraciones. Corazón de tamaño normal. Grandes vasos mediastínicos de trayecto y calibre normales. Pequeñas placas de ateroma calcificadas en aorta descendente. No se observa linfonodos mediastínicos mayores de 10 mm. Esqueleto torácico sin lesiones traumáticas ni infiltrativas. Cálculo calcificado en el cuello vesicular. Imagen focal hipodensa hepática de 11 mm en el segmento V, posiblemente quiste. Medio de contraste en el lumen colónico.
Impresión: Bronquiectasias de lóbulos inferiores. Ateromatosis aórtica. Colelitiasis. Lesión focal hepática que puede corresponder a quiste.